Tomografía computada de tórax

Hallazgos:
Árbol traqueo-bronquial principal permeable. Pulmones adecuadamente insuflados. Aumento de la densidad mal delimitado en vidrio esmerilado asociado a patrón reticular intra lobulillar y algunas bronquioloectasias por tracción, de distribución basal periférica. Nódulo ovalado de bordes lisos, de 7 mm (imagen 204) en segmento lateral de lóbulo medio, posible linfonodo intrapulmonar. Nódulo alargado de base pleural de 9 mm (imagen 189). Pericardio sin alteraciones. Corazón de tamaño normal. Grandes vasos mediastínicos de trayecto y calibre normales. No se observan linfonodos mediastínicos aumentados de tamaño. Adenopatías axilares bilaterales. Esqueleto torácico sin lesiones traumáticas ni infiltrativas evidentes.

Impresión diagnóstica:
Enfermedad pulmonar difusa con elementos de fibrosis, en patrón de neumonia intersticial no específica. Nódulos pulmonares de aspecto indeterminado. Adenopatías axilares bilaterales.